Hallazgos:
Vía aérea principal permeable. No se observa focos de condensación. Nódulo paracisural derecho de 4 mm de diámetro (imagen 136) y opacidad nodular en vidrio esmerilado de aproximadamente 7 mm de diámetro (imagen 186) en el segmento basal-lateral del lóbulo inferior derecho. Nódulos calcificados en ambas regiones apicales, de aspecto benigno. Superficies pleurales y pericardio sin alteraciones. Corazón de tamaño normal. Grandes vasos mediastínicos de trayecto y calibre normales. El tronco de la arteria pulmonar mide 27 mm de diámetro. Ateromatosis cálcica de la aorta, arterias coronarias y vasos supraaórticos. Calcificaciones en válvula aórtica. Corazón de tamaño normal. Calcificaciones en el anillo la válvula mitral. No se observa lesiones óseas traumáticas ni infiltrativas en la columna dorsal.

Impresión:
Nódulos pulmonares del lóbulo inferior derecho, de naturaleza indeterminada. Ateromatosis aórtica, de vasos supraaórticos en arterias coronarias. Calcificaciones de válvula aórtica y mitral.